Hallazgos: Neumonía, sospecha de Covid , sospecha de tromboembolismo pulmonar. Hallazgos. Contraste adecuado de la arteria pulmonar y sus ramas, no se observaron defectos de llenado que sugieran trombos. Tronco arterial pulmonar de calibre normal. Corazón de tamaño normal, no se observa derrame pericárdico. Calcificaciones en arterias coronarias. Aorta de calibre normal, permeable. Arteria subclavia derecha aberrante, como variante anatómica. Linfonodos mediastínicos e hiliares menores de 10 mm. Nódulo heterogéneo tiroideo derecho, con áreas hipodensas y calcificaciones, de aproximadamente 31 mm. Vía aérea principal permeable. Vidrio esmerilado bilateral en todos los lóbulos, con distribución periférica, se acompaña de pequeños focos de condensación en los lóbulos superiores y condensaciones de mayor tamaño peribroncovasculares en língula, lóbulo medio y lóbulos inferiores, asociadas a dilatación bronquial y disminución de volumen. Leve enfisema pulmonar paraseptal. Varios nódulos pulmonares de distribución aleatoria en el lóbulo inferior derecho, sólidos, el mayor de 9 mm. No se observa derrame pleural. Sin lesiones óseas de carácter agresivo.
Impresión diagnóstica: Sin evidencias de tromboembolismo pulmonar. Neumonía multifocal con patrón altamente sugerente de Covid 19 y signos de organización. Nódulos pulmonares en lóbulo inferior derecho, de naturaleza indeterminada. Ateromatosis coronaria. Nódulo tiroideo derecho. Enfisema pulmonar.